Tomografía computada de tórax
Hallazgos: Árbol traqueo-bronquial principal permeable. Pulmones adecuadamente insuflados, sin imágenes de condensación ni nódulos sospechosos. Superficies pleurales y pericardio sin alteraciones. Corazón de tamaño normal. Calcificaciones coronarias. Grandes vasos mediastínicos de trayecto y calibre normales. Placas calcificadas aórticas. No se observan linfonodos mediastínicos aumentados de tamaño. Esófago de calibre normal, no se reconocen imágenes que sugieran la presencia de cuerpo extraño a este nivel. Esqueleto torácico sin lesiones traumáticas ni destructivas.
Impresión diagnóstica: Ateromatosis aórtica y coronaria.